Informe de TC de tórax

Descripción de hallazgos:
Aorta torácica permeable. No se observa hematomas parietales ni flap de disección. Los orígenes de los troncos supraaórticos se encuentran permeables y de calibre conservado, sin embargo, la arteria subclavia izquierda se encuentra trombosada desde aproximadamente 43 mm del origen, inmediatamente distal al nacimiento de la arteria vertebral izquierda. La arteria subclavia derecha está permeable, presenta engrosamiento e irregularidad parietal, parcialmente calcificada. Dilatación aneurismática de aorta descendente a nivel del hiato, por una extensión aproximada de104 mm, con calibre del cuello superior 25 x 25 mm e inferior de 26 x 29mm y un calibre máximo de 43 x 39 mm en su tercio medio. Presenta un ángulo aproximado de 145° de convexidad derecha. Este aneurisma presenta un trombo parcialmente calcificado, muy irregular, con al menos tres áreas de ulceración que alcanzan la superficie externa del vaso. No se observa alteraciones del tejido adiposo perivascular, ni realce de la pared. Otras áreas de engrosamiento parietal hipodenso e irregular con calificaciones en arco, aorta descendente y tronco arterial braquiocefálico derecho. Las arterias coronarias nacen normalmente sus respectivos senos de Valsalva, en este estudio no dirigido se observan en el tronco coronario izquierdo una placa parcialmente calcificada aorto ostial, que aparentemente no produce estenosis significativa. Medidas de la aorta: Segmento Medida (mm) Anillo valvular aórtico 26 x 20 Porción sinusal 30 x 30 x 21 Unión sino-tubular 30 x 30 Aorta ascendente proximal 33 x 34 Aorta ascendente distal 35 x 36 Arco aórtico distal 32 x 33 Istmo 25 x 26 Aorta descendente proximal 25 x 25 Colaterales arteriales sistémicas desde arterias bronquiales, intercostales, frénica derecha y perigástricas. No hay representación de la arteria mamaria derecha. Tronco de la arteria pulmonar de 28 mm de diámetro. Corazón de tamaño conservado, con hipertrofia del ventrículo izquierdo. Calcificaciones de válvula aórtica. Leve derrame pericárdico. No se observa adenopatías mediastínicas Árbol traqueo-bronquial principal permeable. Pulmones adecuadamente insuflados, sin imágenes de condensación ni nódulos sospechosos. Algunos nódulos calcificados, benignos. Esqueleto torácico sin lesiones de aspecto agresivo

Impresión:
Control de enfermedad de Takayasu, oclusión de arterias subclavia izquierda y mamaria interna derecha y numerosas colaterales sistémicas mediastínicas. Aneurisma de la aorta descendente parcialmente trombosado, con úlceras penetrantes. Ateromatosis cálcica coronaria. Hipertrofia ventricular izquierda. Leve derrame pericárdico.